Descripción de hallazgos:
Tráquea y bronquios principales y de calibre normal. En el lóbulo superior derecho se observa un granuloma calcificado. No se observan nódulos pulmonares sospechosos ni focos de condensación. Superficies pleurales normales. Grandes vasos de configuración y calibre conservado. Corazón de tamaño normal. No se observan linfonodos hiliares o mediastínicos aumentados de tamaño. Glándulas suprarrenales normales. Linfonodo axilar izquierdo calcificado.

Impresión diagnóstica:
Examen sin hallazgos sugerentes de diseminación secundaria intratorácica.